Hallazgos:
Examen técnicamente adecuado, con buena opacificación de la arteria pulmonar y sus ramas. No se observan defectos de llene en el árbol arterial pulmonar compatibles con trombos. Tronco de la arteria pulmonar aumentado de calibre, mide 36mm de diámetro. Cámaras cardiacas de tamaño conservado, con relación VD/VI < 1. Leve derrame pericárdico. Grandes vasos mediastínicos sin alteraciones. Linfonodos mediastínicos aumentados de tamaño, el mayor de ellos de hasta 25mm. Derrame pleural laminar bilateral. Árbol traqueo-bronquial principal permeable. Pulmones moderadamente insuflados, con pequeñas bandas atelectásicas bibasales y algunas opacidades basales periféricas en vidrio esmerilado, probablemente por hipoinsuflación. Leve enfisema pulmonar centrolobulillar bilateral. No identifico nódulos sospechosos. Esqueleto torácico sin lesiones. Nódulo suprarrenal izquierdo con densidad de -10UH, compatible con adenoma

Impresión:
Examen sin evidencias de tromboembolismo pulmonar. Aumento de calibre de arteria pulmonar asociado a leve derrame pericárdico, hallazgos que pueden estar en contexto de hipertensión pulmonar. Derrame pleural laminar bilateral Enfisema pulmonar. Adenoma suprarrenal izquierdo.